Antecedentes:
Estenosis aórtica severa. Aneurisma de la aorta ascendente.

Hallazgos:
Gruesas calcificaciones en el plano de la raíz aórtica. Aorta ascendente dilatada, alcanza un diámetro máximo de 50 mm. No identifico placas parietales calcificadas significativas en este segmento. Placas cálcicas en región sinusal, en el arco y aorta descendente. Troncos vasculares supraaórticos de configuración habitual y calibre conservado. Pericardio fino, sin derrame ni adherencias a la pared anterior del tórax. Distancia amplia entre el borde posterior del esternón y la pared del VD. Corazón de tamaño normal. Calcificaciones en vasos coronarios. Tronco arterial pulmonar de calibre normal. Vía aérea central principal permeable. No se observan focos de condensación. Nódulos pulmonares menores de entre 3 y 4 mm en lóbulo superior derecho (imágenes 55 y 62), en língula (imagen 74, subpleurales en lóbulos inferiores izquierdo (imagen 94) y derecho (imagen 81). Hay un nódulo pulmonar basal posterior derecho de mayor tamaño, que mide 7 mm (imagen 76). Bandas parenquimatosas en bases pulmonares, posiblemente atelectásicas. No se identifican adenopatías mediastínicas. Esqueleto torácico sin lesiones agresivas evidente. Lesión de estirpe lipomatosa en pilar diafragmático derecho.

Impresión:
Estenosis cálcica valvular aórtica. Leve ateromatosis cálcica aórtica y dilatación de la aorta ascendente (50 mm), con placas en región sinusal. Ateromatosis de vaso coronario. Nódulos pulmonares indeterminados.